Informe de TC de tórax

Hallazgos:
Vía aérea central principal permeable. No identifico focos de condensación ni nódulos mayores de 3 mm. Corazón de tamaño normal. Tenues calcificaciones coronarias. Pericardio fino, sin derrame. Superficies pleurales sin alteraciones. Grandes vasos mediastínicos de calibre y trayecto conservado. Linfonodos mediastínicos de tamaño normal. Esqueleto torácico sin lesiones agresivas evidentes.

Impresión diagnóstica:
Estudios sin hallazgos sugerentes de neoplasia primaria. Ateromatosis coronaria.